Hallazgos: Árbol traqueo-bronquial principal permeable. Pulmones hipoinsuflados, sin imágenes de condensación ni nódulos. Bandas atelectásicas en segmentos basales bilaterales y subsegmentarias en la língula y lóbulo medio. Superficies pleurales y pericardio sin alteraciones. Corazón de tamaño normal. Grandes vasos mediastínicos de trayecto y diámetro normales. Ateromatosis calcificada aorticas y coronarias. No se observan linfonodos mediastínicos aumentados de tamaño. Existen algunos linfonodos subcarinales y paratraqueales calcificados. Espondilosis dorsal.
Impresión: Bandas atelectásicas en segmentos basales bilaterales y subsegmentarias en la língula y lóbulo medio. Ateromatosis calcificadas aorticas y coronarias. Espondilosis dorsal.